Descripción de hallazgos: Tubo endotraqueal con su extremo distal insinuado en el bronquio fuente derecho Vía venosa central yugular derecha con su extremo distal en aurícula derecha Traquea y bronquios principales de calibre conservado y permeables Arco áortico, tronco de arteria pulmonar de calibre normal Corazón levemente a aumentado de tamaño en forma difusa. No se observa derrame pericardico. No se observa adenopatías mediastínicas. Parénquima pulmonar de adecuada transparencia. Opacidad de relleno alveolar en los segmentos basales bilaterales mayor a izquierda con broncograma aéreo No se observa masas No se observa derrame pleural ni neumotórax.
Impresión: Hallazgos compatibles con focos de condensación bibasales. Leve cardiomegalia